Hallazgos:
Árbol traqueo bronquial principal permeable. En el parénquima pulmonar no observo nódulos ni masas sospechosas, tampoco áreas de consolidación. En el mediastino no observo linfonodos mayores de 10 mm. Hay numerosos linfonodos pre vasculares con diámetros entre los 4 y 5 mm. Aorta y arteria pulmonar de calibre normal. Esófago torácico de caracteres normales. Corazón aumentado de tamaño. No observo derrame pleural ni pericárdico. En ventana ósea no observo signos de una lesión.

Impresión:
Sin hallazgos de significado patológico específico.